INFORME DE TC DE TÓRAX
HALLAZGOS: Árbol traqueo-bronquial permeable. Pulmones adecuadamente insuflados, sin imágenes de condensación ni nódulos mayores a 3 mm. Mínimo enfisema pulmonar. Superficies pleurales y pericardio sin alteraciones. Corazón de tamaño normal. Grandes vasos mediastínicos de trayecto y calibre normales. Ateroma mixto del arco y segmento descendente de la aorta torácica. No se observan linfonodos mediastínicos aumentados de tamaño. Esqueleto torácico sin lesiones. HALLAZGOS: Tomografía computada de tórax sin hallazgos patológicos significativos.